TC de tórax

Antecedentes:
Fibrosis pulmonar. Se cuenta con examen de 2017.

Hallazgos:
Vía aérea principal permeable. No se observa focos de condensación. Persiste sin cambios significativos el leve retículo periférico pulmonar bilateral de predominio basal, asociado a escasas bronquiolectasias por tracción fundamentalmente en la base izquierda. No se observa panal. Nódulos pulmonares sólidos en los lóbulos superiores de hasta 7 mm, estables. Bandas parenquimatosas y nódulo calcificado de aspecto secuelar apicoposterior de lóbulo superior izquierdo. No se observa derrame pleural ni pericárdico. Grandes vasos mediastínicos de calibre normal. Placas de ateroma parcialmente calcificadas parietales en la aorta. Corazón de tamaño normal. Linfonodos mediastínicos sin cambios. Pequeña hernia hiatal por deslizamiento. Aumento de tamaño del lóbulo tiroideo derecho, con un nódulo hipodenso que se extiende al mediastino superior. Nódulos hipodensos hepáticos de aspecto quístico. Sin lesiones óseas de carácter agresivo.

Impresión diagnóstica:
Enfermedad pulmonar difusa con mínima fibrosis, estable. Pequeña hernia hiatal. Bocio y nódulo tiroideo derecho. Ateromatosis aórtica.